TC DE TÓRAX
HALLAZGOS: Árbol tráqueo-bronquial principal permeable. Dilatación del tronco de la arteria pulmonar (3,5 cm). Aorta de calibre normal. Enfermedad pulmonar difusa, caracterizada por patrón septal y aumento de densidad en vidrio esmerilado, sin evidencias de fibrosis. Derrame pleural bilateral de moderada cuantía. No se observa linfonodos mediastínicos aumentados de tamaño. Cámaras cardiacas aumentadas de tamaño. Placas calcificadas en las paredes aorticas y territorio de arterias coronarias.
IMPRESIÓN DIAGNÓSTICA: Los hallazgos descritos son compatibles con edema pulmonar secundario a falla cardiaca. No se observa elementos de fibrosis pulmonar ni compromiso enfisematoso. Dilatación del tronco de la arteria pulmonar lo que puede traducir hipertensión pulmonar. Ateromatosis calcica aortica y coronaria.